Informe de TC de tórax

Descripción de hallazgos:
Examen limitado por artefacto de movimiento Árbol tráqueo-bronquial principal permeable. Pulmones hipoinsuflados. Opacidades lineales de aspecto atelectásico bilaterales, asociado a tenue opacidad en vidrio esmerilado bibasal con engrosamiento septal perfireico. No se observa derrame pleural ni neumotórax. Linfonodos mediastínicos de tamaño normal. Corazón de tamaño normal. No se observa derrame pericardico. Grandes vasos mediastínicos de trayecto y calibre normales. Placas aisladas de ateroma calcificadas

Impresión diagnóstica:
Signos de edema intersticial con bandas atelectasicas bibasales. Ateromatosis calcica de aorta torácica.